INFORME DE TC DE TÓRAX
DESCRIPCIÓN DE HALLAZGOS: Árbol traqueobronquial principal permeable. Engrosamiento de las paredes bronquiales y bronquiectasias cilíndricas bilaterales. En los segmentos basales posteriores de ambos lóbulos inferiores, se identifican focos de condensación con broncograma aéreo, mas notorio a izquierda.. En el segmento medial del lóbulo medio, se observa una opacidad de relleno alveolar, con algunas áreas parcheadas de atenuación en vidrio esmerilado. No se identifican nódulos mayores de 4 mm. No se observa derrame pleural. Corazón de tamaño normal, con placas ateromatosas calcificadas de vasos coronarios. Calcificación del anillo mitral. No se observa derrame pleural ni pericárdico.. Grandes vasos mediastínicos de calibre y trayecto conservados. Placas ateromatosas calcificadas aórticas y de vasos supraaórticos. No se observa linfonodos mediastínicos aumentados de tamaño. Esqueleto torácico sin lesiones traumáticas ni infiltrativas evidentes. En el lóbulo tiroideo derecho se observa dos imágenes nodulares hipodensas.
IMPRESIÓN: Focos de condensación de ambos lóbulos inferiores sugerente de neumonía. Dada su distribución, considerar aspiración. Opacidad de relleno alveolar del lóbulo medio, de aspecto inflamatorio - infeccioso. Ateromatosis calcificada aórtica y de vasos coronarios. Nódulos tiroideos derechos.